TC de tórax

Hallazgos:
Las opacidades en vidrio esmerilado de los lóbulos superiores se han aumentado al comparar con estudio anterior. También han evolucionado las opacidades de vidrio esmerilado en los lóbulos inferiores hacia focos de condensación y bandas parenquimatosas de distribución preferentemente peribronquial. Derrame pleural bilateral, leve a moderado, mayor que en estudio anterior. No se observan nódulos. Grandes vasos y corazón sin cambios. Linfonodos mediastínicos de tamaño normal. Tubo traqueal bien posicionado. Líquido libre intraabdominal peri hepático y peri esplénico. Edema de la pared vesicular.

Impresión:
Aumento del compromiso pulmonar al comparar con estudio anterior. Aumento del derrame pleural bilateral.